TC de tórax

Hallazgos:
Tráquea y bronquios principales permeables. Banda parenquimatosa aspecto cicatricial en lóbulo superior izquierdo. No se observan focos de condensación. Granuloma calcificado en el lóbulo superior izquierdo. No se identifican nódulos sospechosos. Estructura vascular prominente y periférica en el nódulo de 1, sin evidente ovillo vascular en este estudio sin contraste. Aorta torácica y arteria pulmonar de calibre conservado. Placas de calcio de la pared aórtica y arterias coronarias. Corazón de tamaño normal. No se observan adenopatías hiliares o mediastínicas. Linfonodos cervicales inferiores y axilares dentro de límites normales. En la estructura ósea no se observan nuevo lesiones destructivas o infiltrativas. Atrofia de la musculatura pectoral izquierda (síndrome de Poland)

Impresión diagnóstica:
Examen sin hallazgos sugerentes diseminación en el tórax. Aterosclerosis aórtica y coronaria.